Tomografía computada de tórax

Hallazgos:
Examen técnicamente adecuado, con buena opacificación de la arteria pulmonar y sus ramas. No se observan defectos de llene en el árbol arterial pulmonar compatibles con trombos. Cámaras cardiacas de tamaño conservado, con relación VD/VI < 1. Tronco de la arteria pulmonar de calibre normal, mide 28 mm a nivel de la bifurcación. Leve dilatación de la arteria pulmonar izquierda. El resto de los grandes vasos mediastínicos presentan calibre y trayecto normales. No se observan linfonodos mediastínicos aumentados de tamaño. Superficies pleurales y pericardio sin alteraciones. Árbol traqueo-bronquial principal permeable. Opacidades en vidrio esmerilado bilaterales, de predominio periférico, algo mayor a derecha, asociadas a atelectasias subsementarias bibasales. No se observan focos de condensación ni nódulos sospechosos. Esqueleto torácico sin lesiones traumáticas ni destructivas. Espondilosis dorsal.

Impresión diagnóstica:
Examen sin evidencias de tromboembolismo pulmonar. Hallazgos sugerentes de neumonía por COVID-19.